TC de tórax

Hallazgos:
Árbol tráqueo-bronquial principal permeable. Grandes vasos mediastínicos de trayecto y calibre normal. No han aparecido nuevos nódulos pulmonares. Algunos nódulos pulmonares visibles en tomografía computada previa han desaparecido, otros han disminuido de tamaño y otros permanecen estables. No se observa derrame pleural. No se observa linfonodos mediastínicos aumentados de tamaño. Corazón de tamaño normal. Catéter de quimioterapia con su extremo distal en vena cava superior.

Impresión diagnóstica:
Disminución de tamaño y desaparición de la mayoría de los nódulos pulmonares preexistentes y estabilidad de los restantes.